TC de tórax

Descripción de hallazgos:
Vía aérea principal permeable. No se observan imágenes de condensación. Pequeños nódulos y micronódulos pulmonares de distribución centrolobulillar, algunos de ellos cavitados, asociados a imágenes quísticas de hasta 6 mm, algunas de ellas de pared definida, bilaterales, de predominio en los lóbulos superiores. Leve enfisema paraseptal y centrolobulillar bilateral. No se observa derrame pleural ni neumotórax. Grandes vasos mediastínicos de trayecto y calibre normales. Corazón de tamaño normal. Linfonodos mediastínicos e hiliares de tamaño normal. Imagen focal hipodensa renal derecha de 11 mm. Cuerpo extraño metálico lineal abdominal paraaórtico izquierdo.

Impresión:
Los hallazgos descritos en el parénquima pulmonar son compatibles con histiocitosis de células de Langerhans. Enfisema pulmonar.